Descripción de hallazgos:
Examen limitado por artefacto de movimiento. Árbol tráqueo bronquial principal de calibre normal, permeable. Tubo endotraqueal con extremo distal a nivel de la carina. Pulmones regularmente insuflados, con compromiso difuso y bilateral caracterizado fundamentalmente por áreas en vidrio esmerilado y septos engrosados. Aumento de grosor del intersticio peribroncovascular en los sectores hiliares, no asi en el parénquima pulmonar. Los vasos mediastínicos principales de configuración habitual. No se observa linfonodos aumentados de tamaño a ese nivel. No hay evidencias de derrame pleural. Existe un tubo pleural que ingresa por la región torácica anterior derecha, con extremo distal en el espacio pleural. Vía venosa central con extremo distal en vena cava superior. Aumento del tamaño de corazón, con dilatación global, de cavidades, en especial en la aurícula derecha. Signos de trombosis parcial de la vena yugular derecha.

Impresión:
Los hallazgos descritos en el parénquima pulmonar son inespecíficos. En un contexto clinico de instalación aguda el diagnóstico más probable desde el punto de vista de las imágenes es un edema pulmonar cardiogénico, y como diagnósticos diferenciales una neumonia eosinofila aguda o neumonitis por hipersensibilidad aguda. En un cuadro de instalación subaguda los diagnósticos diferenciales incluirían infección o alguna neumonia intersticial idiopática. Tubo oro traqueal descendido, mal posicionado, con extremo distal a nivel de la carina.